TC de tórax
Hallazgos: Árbol tráqueo-bronquial principal permeable. Grandes vasos mediastínicos de trayecto y calibre normal. Pulmones bien insuflados, sin sombras de condensación. Nódulos pulmonares bilaterales, el mayor de ellos de 6 mm en el segmento basal anteromedial del lóbulo inferior izquierdo. No se observa derrame pleural. Linfonodos paratraqueal superior izquierdo, gastrohepáticos, paraaórticos y retroperitoneales de hasta 12 mm. Corazón de tamaño normal.
Impresión diagnóstica: Nódulos pulmonares bilaterales de aspecto indeterminado. Linfonodos paratraqueales, gastrohepáticos, paraaórticos y retroperitoneales aumentados de tamaño.